INFORME DE TC DE TÓRAX

DESCRIPCIÓN DE HALLAZGOS:
La aorta torácica, troncos arteriales supraaórticos y arterias pulmonares de calibre normal, permeables. No se identifica trombos murales, hematomas ni flap de disección. Tronco de la arteria pulmonar mide 21 mm, sin trombos en sus ramas principales. Orígenes de las arterias coronarias, tronco celíaco, arteria mesentérica superior y arteria renal izquierda permeables. Arteria polar para el riñón derecho. No se incluye la arteria renal derecha en los cortes abdominales. Corazón de tamaño normal. No se observa derrame pericárdico No se observa derrame pleural. No se observa linfonodos mediastínicos mayores a 10 mm. Árbol traqueo-bronquial principal permeable. Clips quirúrgicos cervicales inferiores. Atelectasia en banda del segmento apical del lóbulo superior derecho. No se observa imágenes de condensación ni nódulos de aspecto sospechoso. No se observa lesiones óseas traumáticas ni infiltrativas.

IMPRESIÓN DIAGNÓSTICA:
Sin hallazgos significativos.